TC de tórax
Hallazgos: Árbol traqueo-bronquial principal permeable. No se observan imágenes de condensación. Pequeños nódulos pulmonares sin cambios. Se ha hecho visible un nódulo apical derecho no mayor de 3 mm. Superficies pleurales y pericardio sin alteraciones. Corazón de tamaño normal. Grandes vasos mediastínicos de trayecto y calibre normales. El tronco de la arteria pulmonar mide 24 mm, la raíz de la Aorta mide 32 mm. No se observan linfonodos mediastínicos mayores a 10 mm. Esqueleto torácico sin lesiones. Nódulos hiperdensos bilaterales en tejido mamario, el mayor de 7.6 mm en mama izquierda. Granulomas calcificados en el segmento V del hígado.
Impresión: Pequeños nódulos pulmonares no mayores de 3 mm, sólo uno de ellos no visible previamente. Nódulos mamarios de aspecto indeterminado.